Descripción de hallazgos:
Dolor torácico, descartar tromboembolismo pulmonar. Hallazgos. Adecuado contraste de la arteria pulmonar y sus ramas. No se observa defectos de llene que sugieran trombos. Tronco de la arteria pulmonar de calibre normal. Corazón de tamaño normal, no se observa derrame pericárdico. Aorta torácica de calibre normal. Hernia hiatal con ascenso del fondo y parte del cuerpo gástrico al tórax. No se observa derrame pleural ni adenopatías. Vía aérea principal permeable. Divertículo traqueal posterolateral derecho. No se observa focos de condensación ni nódulos pulmonares de carácter sospechoso. Bandas atelectásicas basales izquierdas. Sin lesiones óseas de carácter agresivo.

Impresión:
Sin evidencia tromboembolismo pulmonar. Hernia hiatal.